Hallazgos:
Árbol traqueo-bronquial principal permeable. Bandas atelectásicas bibasales. Pulmones sin imágenes de condensación ni nódulos mayores de 4 mm. Nódulo calcificado del segmento apical del LSD de 2 mm (imagen 47), benigno. Superficies pleurales y pericardio sin alteraciones. Corazón de tamaño normal. Grandes vasos mediastínicos de trayecto y calibre normales. No se observan linfonodos mediastínicos aumentados de tamaño. Esqueleto torácico sin lesiones traumáticas ni infiltrativas evidentes.

Impresión:
Examen sin evidencia de diseminación torácica de neoplasia conocida.